Descripción de hallazgos:
Se obtiene contraste adecuado de la arteria pulmonar y sus ramas. El tronco de la arteria pulmonar se observa de calibre normal. No identifico defectos de llene sugerentes de trombo. Cámaras cardíacas de tamaño normal. Relacion ventrículo derecho-ventrículo izquierdo menor a 1. Arbol traqueobronquial principal permeable. No se observa foco de condensación. No se observa derrame pleural. Finas imágenes lineales de aspecto residual en el segmento lingular. Escasas placas ateromatosas calcificadas en el arco aórtico.

Impresión:
Examen negativo para tromboembolismo pumonar.